TOMOGRAFÍA COMPUTADA DE TÓRAX
HALLAZGOS: Vía aérea principal permeable. Opacidades en vidrio esmerilado multifocales parcheadas bilaterales de distribución tanto periférica como central y pequeños focos de condensación de morfología en banda en los lóbulos inferiores. No se observa derrame pleural. Grandes vasos mediastínicos de calibre normal. Calcificaciones parietales aórticas y en troncos supraaórticos. Corazón de tamaño normal, no se observa derrame pericárdico. Pequeñas calcificaciones en arterias coronarias. No se identifican adenopatías. Sin lesiones óseas de carácter agresivo.
IMPRESIÓN: Hallazgos tomográficos altamente sospechosos de neumonía por Covid 19. Ateromatosis aortocoronaria.